INFORME DE TC DE TÓRAX
HALLAZGOS: Tubo endotraqueal a 22 mm. de la carina. Vía venosa central con extremo distal en vena cava superior. Árbol tráqueo-bronquial principal permeable. Grandes vasos mediastínicos de trayecto y calibre normal. Opacidades parenquimatosas nodulares centrolobulillares en ápice pulmonar derecho con tendencia a confluir hacia la periferia del mismo lóbulo. Focos de condensación con broncograma aéreo en segmentos basales de ambos pulmones No se observa derrame pleural. No se observa linfonodos mediastínicos aumentados de tamaño. Corazón de tamaño normal, en límite superior. Aumento difuso de tamaño de la glándula tiroides. Sonda enteral con extremo distal en fondo gástrico.
IMPRESIÓN: Opacidades nodulares centrolobulillares y focos de condensación bi basales. Bocio difuso.